Tomografía computada de tórax
Hallazgos: Tráquea y bronquios permeables. No se observan focos de condensación. En el segmento posterior del lóbulo inferior izquierdo, adyacente a la superficie diafragmática se observa pequeño nódulo de 6 mm, con una calcificación central, sugerente de un linfonodo intrapulmonar. Con uso de contraste no se observan cambios significativos. Corazón y grandes vasos sin variaciones. Nódulo tiroideo izquierdo descrito en estudio anterior. Pequeño nódulo tiroideo de 5 mm, también en el lóbulo izquierdo.
Impresión diagnóstica: Pequeño nódulo basal izquierdo con aspecto de un linfonodo parcialmente calcificado. Pequeños nódulos tiroideos izquierdos.